Descripción de hallazgos: Árbol tráqueo-bronquial principal permeable. Traqueocele posterolateral derecho. Grandes vasos mediastínicos de trayecto y calibre normal. Pulmones bien insuflados, sin imágenes de condensación. Opacidad lineal de aspecto atelectásico en el segmento medial del lóbulo medio. Persisten nódulos sólidos en segmento basal posterior del LID y basal lateral del LII de 3 y 2 mm respectivamente, sin cambios respecto a examen anterior. Opacidad nodular en segmento lingular inferior sin variaciones. No se observa derrame pleural. No se observa linfonodos mediastínicos aumentados de tamaño. Corazón de tamaño normal.
Impresión diagnóstica: Persisten nódulos pulmonares de naturaleza indeterminada sin cambios respecto a examen previo.